HALLAZGOS:
Árbol tráqueo-bronquial principal permeable. Grandes vasos mediastínicos de trayecto y calibre normal. Pulmones bien insuflados, sin sombras de condensación. Se observa al menos 7 nodulos en el pulmón derecho, el mayor de aproximadamente 5 mm de diámetro en el lobulo inferior derecho. En el pulmon izquierdo se identifica al menos 5 nodulos, el mayor de ellos de 8 mm en el segmento basal anteromedial del lobulo inferior izquierdo. No se observa derrame pleural. No se observa linfonodos mediastínicos aumentados de tamaño. Corazón de tamaño normal.

IMPRESIÓN DIAGNÓSTICA:
Nódulos pulmonares bilaterales, compatibles con metástasis.